ANTECEDENTES CLÍNICOS: Obs fracturas costales.
HALLAZGOS: Tráquea y bronquios permeables. No se observan focos de condensación. Opacidades lineales irregulares periféricas de predominio basal bilateral. No se observa evidente fibrosis. Superficies pleurales normales. Corazón y grandes vasos de aspecto tomográfico conservado. Calcificación en la válvula aórtica. Linfonodos hiliares y mediastínicos sin alteraciones. Fractura del aspecto anterior de la tercera, cuarta y quinta costilla derecha con signos de consolidación en evolución. No se observan colecciones en la pared torácica.
IMPRESIÓN: Fracturas costales derechas con signos de consolidación en evolución. Signos de enfermedad pulmonar intersticial inicial.